Informe de TC de tórax
Descripción de hallazgos: Aorta torácica de calibre normal en todos sus segmentos, sin estenosis ni imágenes sugerentes de hematomas intramurales o disección. Leve ateromatosis hipodensa del arco aórtico y aorta descendente. Presenta un calibre máximo de 32 mm en aorta ascendente proximal, 25 mm en el arco, 23 mm en tercios proximal y medio de la aorta descendente y 20 mm a nivel de la unión toracoabdominal. Raíz aórtica de calibre normal, con medidas aproximadas de: Anillo 20 x 25 mm Región sinusal 28 x 29 x 32 mm Unión sino tubular 27 x 27 mm Troncos supraaórticos de origen convencional y permeables, con leve ateromatosis hipodensa en origen de subclavia izquierda. Corazón de tamaño normal. Calcificaciones en vasos coronarios. Pericardio fino, sin derrame. Superficies pleurales sin alteraciones. No identifico linfonodos mediastínicos ni axilares aumentado de tamaño. Vía aérea central principal permeable. No se observan focos de condensación ni nódulos pulmonares sospechosos. Esqueleto torácico sin lesiones agresivas evidentes. Discretas densidades reticulares en el aspecto medial del lóbulo inferior derecho adyacentes a los cambios osteodegenerativos de la columna dorsal, hallazgo sin traducción patológica. Nódulo tiroideo derecho de 7 mm. Cálculos calcificados en la vesícula biliar.
Impresión: Estudio sin signos de patología aórtica aguda. Leve ateromatosis aórtica y de vasos supraaórticos. Ateromatosis en vasos coronarios. Nódulo tiroideo derecho. Colecistolitiasis.